Informe de TC de tórax

Hallazgos:
Árbol tráqueo-bronquial principal permeable. Grandes vasos mediastínicos de trayecto y calibre normal. Calcificaciones aórticas y coronarias. Extensas áreas de panalización de predominio basal asociado a bronquiectasias y bronquioloectasias por tracción. Enfisema paraseptal y centrolobulillar de predominio en lóbulos superiores. Nódulo de 2 mm en segmento superior de LII. No se observa derrame pleural. No se observa linfonodos mediastínicos aumentados de tamaño. Corazón de tamaño aumentado.

Impresión:
Enfermedad pulmonar intersticial con extensa fibrosis. Enfisema pulmonar. Nódulo pulmonar de naturaleza indeterminada. Cardiomegalia.